Informe de TC de tórax

Antecedentes:
Neoplasia de colon. Quimioterapia. Se dispone de tomografía de abdomen de diciembre de 2017

Hallazgos:
Tráquea y bronquios permeables. No se observan nódulos mayores de 3 mm. Opacidades en vidrio esmerilado peribronquiales en el lóbulo inferior derecho, algunas de ellas con área central de menor densidad. Banda atelectásica subsegmentaria basal derecha. Superficies pleurales normales. Aorta torácica y arteria pulmonar de calibre conservado. Catéter venoso en vena cava superior. Corazón de tamaño normal. Linfonodos hiliares y mediastínicos de tamaño normal. Estructura ósea sin lesiones destructivas o infiltrativas.

Impresión:
Examen sin hallazgos sugerentes de diseminación en el tórax. Focos de vidrio esmerilado peribronquiales en el LID con aspecto de neumonia organizada.